TC de tórax
Hallazgos: Se logra adecuado contraste a nivel de arteria pulmonar y ramas segmentarias, con deficiente llegada del medio de contraste a las ramas periféricas de ambas bases pulmonares. No se observan defectos de llene sugerentes de trombos. Arteria pulmonar a nivel de la bifurcación de calibre normal, pero se observan ambas arteria interlobares dilatadas mayor a derecha, traduciendo signos de hipertensión pulmonar. Cardiomegalia global con prominencia de cavidades izquierdas. Árbol tráqueo-bronquial principal permeable. Grandes vasos mediastínicos de trayecto y calibre normal. Ateromatosis cálcica aórtica y coronaria. Pulmones hipoinsuflados. Se observa opacidad en vidrio esmerilado difusa que puede estar en el contexto de hipoinsuflación pulmonar. Opacidades nodulares mal definidas en segmento anterior del lóbulo superior derecho en configuración en árbol en brote compatible con diseminación endobronquial. Pequeña bula subpleural de 13 mm apical derecha. No se observa derrame pleural. Adenopatías mediastínicas pretraqueales, subcarinales y en ventana aorto pulmonar. Múltiples imagenes líticas en columna dorsal, esternal y parrilla costal bien definidas, algunas de ellas impresionan comprometer la cortical ósea y otras presentan esclerosis adyacente.
Impresión: Examen sin evidencias de tromboembolismo pulmonar. Opacidades nodulares en lóbulo superior derecho asociado a adenopatías. Considerar micobacterias. Cardiomegalia global Dilatación de arterias interlobares lo que puede estar en contexto de hipertensión pulmonar Ateromatosis cálcica aórtica y coronaria. Múltiples áreas líticas en columna dorsal, esternal y parrilla costal. Considerar dentro de los diagnósticos diferenciales implantes secundarios o mieloma múltiple.